Tomografía computada de tórax
Antecedentes clínicos de cáncer de colon perforado en etapificación. Hallazgos. Tráquea y bronquios principales de calibre normal, permeables. Leve derrame pleural bilateral. Atelectasia de segmentos posteriores de los lóbulos inferiores. No se identifica lesiones nodulares pulmonares. Discreto engrosamiento intersticial periférico liso bilateral. Corazón de tamaño normal. Grandes vasos mediastínicos de calibre normal. No se identifican adenopatías en mediastino. Glándula tiroides con nódulos hipodensos bilaterales, uno parcialmente calcificado, de 10 mm. No se identifican lesiones óseas destructivas. Neumoperitoneo, posiblemente en contexto postquirúrgico. Sobredistensión de la vesícula biliar. Líquido libre peritoneal en goteras parietocólicas.
Impresión: Examen sin evidencias de diseminación al tórax por su enfermedad de base. Leve derrame pleural bilateral. Leve edema pulmonar. Nódulos tiroideos.